Tomografía computada de tórax

Hallazgos:
Adecuado contraste de arteria pulmonar y ramas principales. No se observa defecto de llene sugerente de trombos. Arteria pulmonar de calibre normal, mide 26 mm. Corazón de tamaño conservado, con relación ventrículo derecho - ventrículo izquierdo menor a 1. aorta torácica de calibre conservado. La aorta ascendente mide 24 mm y 20 mm. Adenopatía subcarinal de 10 mm. Árbol traqueo bronquial principal permeable. Diafragmas ascendidos. Condensación y atelectasia de lóbulo inferior izquierdo de menor tamaño, la del lóbulo medio y língula se mantienen de similares características. Derrame pleural laminar izquierdo. No se observan lesiones en el esqueleto torácico.

Impresión:
Examen sin evidencias de tromboembolismo pulmonar. Condensación y atelectasia parcial del lóbulo medio y língula sin cambios. Disminución de tamaño de la condensación del lóbulo inferior izquierdo. Derrame pleural laminar izquierdo. Adenopatía subcarinal.